TC DE TÓRAX

DESCRIPCIÓN DE HALLAZGOS:
Aorta de calibre normal, sin evidencias de hematoma intramural. Se observa un pseudo aneurisma adyacente a la emergencia del tronco celíaco, de 8 mm, de similar magnitud que en tomografía computada previa. Tráquea y vía aérea principal permeable. No se observan focos de condensación. Corazón de tamaño normal. Relación VD - VI menor a 1. No se identifican adenopatías mediastínicas. No hay derrame pericárdico o derrame pleural. Placa ateromatosa mixta adyacente en la arteria mesentérica e inferior, sin cambios.

IMPRESIÓN:
Completa desaparición del hematoma intra mural aórtico tipo B (sin cambios significativos respecto a tomografía computada de Agosto del 2009).